Tomografía computada de tórax

Hallazgos:
Vía aérea central permeable. Parénquima pulmonar de volumen, y arquitectura normales, sin foco de condensación ni signos de enfermedad pulmonar intersticial. El corazón y vasos del mediastino de calibre y trayecto normales. Pequeña hernia hiatal. Remanente tímico, sin áreas nodulares. No hay derrame pleural, ni pericárdico. No se demostró linfoadenopatías mediastínicas.

Impresión:
Sin hallazgos de significado patológico.